Tomografía computada de tórax

Hallazgos:
Examen técnicamente adecuado, con buena opacificación de la arteria pulmonar y sus ramas. No se observan defectos de llene en la arteria pulmonar y sus ramas principales compatibles con trombos. Tronco de la arteria pulmonar de 18 mm de diámetro. Cámaras cardiacas de tamaño conservado, con relación VD/VI < 1. Aorta torácica de calibre y trayecto conservado. Adenopatias mediastínicas a nivel paratraqueal bilateral y prevasculares de hasta 10 mm. Adenopatías cervicales inferiores a izquierda. Extenso derrame pleural bilateral. Severo derrame pericárdico. Árbol traqueo-bronquial principal permeable, con algunas secreciones a nivel de la tranquea. Tubo endotraqueal con extremo distal a 10 mm de la carina. Condensación y atelectasia completa de ambos lóbulos inferiores, con compromiso parcial de ambos lóbulos superiores y lóbulo medio. Focos de relleno alveolar a nivel de LM y língula. Catéter venoso central yugular izquierdo con extremo distal en vena cava superior. Esqueleto torácico sin lesiones traumáticas ni infiltrativas evidentes.

Impresión diagnóstica:
Examen sin evidencias actuales de tromboembolismo pulmonar. atelectasia completa de ambos lóbulos inferiores. Extenso derrame pleural bilateral asociado a derrame pericardico y ascitis. Adenopatias mediastínicas y cervicales inferiores izquierdas.